Tomografía computada de tórax
Descripción de hallazgos: Examen técnicamente adecuado, con buena opacificación de la arteria pulmonar y sus ramas. No se observan defectos de llene en el árbol arterial pulmonar compatibles con trombos. Tronco de la arteria pulmonar de 20 mm de diámetro. Cámaras cardiacas de tamaño conservado, con relación VD/VI < 1. Grandes vasos mediastínicos sin alteraciones. Leve ateromatosis calcificada del arco aórtico, aorta descendente y troncos supraaórticos. No se observan linfonodos mediastínicos aumentados de tamaño. Superficies pleurales y pericardio sin alteraciones. Árbol traqueo-bronquial principal permeable. Pulmones sin imágenes de condensación ni nódulos. Leve a moderado enfisema de mayormente centrolobulillar en ambos lóbulos superiores, de predominio apical. Opacidades reticulares en el aspecto declive de ambos campos pulmonares de aspecto hipoventilatorio. Esqueleto torácico sin lesiones óseas destructivas ni traumáticas agudas.
Impresión: Examen sin evidencias de tromboembolismo pulmonar. Leve a moderado enfisema pulmonar, de predominio apical bilateral. Leve ateromatosis calcificada aórtica y de vasos supraaórticos.